Antecedentes clínicos: Neoplasia gástrica. Control.
Descripción de hallazgos: Tráquea y bronquios permeables. No se observan focos de condensación o nódulos mayores de 3 mm. Superficies pleurales normales. Vía venosa en vena cava superior. Aorta torácica y arteria pulmonar de calibre conservado. Corazón de tamaño normal. No se observan adenopatías hiliares o mediastínicas. Estructura ósea sin lesiones destructivas o infiltrativas.
Impresión: Examen sin hallazgos sugerentes de diseminación en el tórax.